TC DE TÓRAX

HALLAZGOS:
Vía aérea central permeable. Foco de condensación lingular peribroncovascular sin cambios significativos respecto a examen previo. Pequeños nódulos adyacentes en la periferia de la condensación. Ha aparecido un pequeño foco de condensación basal derecho periférico. En el parénquima se han hecho evidentes incontables y tenues pequeños nódulos de hasta 2 mm. Sólo unos pocos tienen 3 o 4 mm. Leve derrame pleural bilateral, a derecha en leve mayor cuantía que en examen previo. No se observa neumotórax. Linfonodos mediastínicos, hiliares izquierdos y cervicales inferiores aumentados de tamaño, asociados a leve aumento de densidad del tejido adiposo mediastínico, que no ha variado significativamente respecto a examen previo. Grandes vasos mediastínicos de calibre normal. Corazón de tamaño conservado. Leve derrame pericárdico. Signos de edema del tejido adiposo subcutáneo en la pared torácica.

IMPRESIÓN:
Adenopatías mediastínicas, hiliares izquierdas y cervicales inferiores asociadas a cambios de aspecto inflamatorio del tejido adiposo mediastínico sin cambios. Foco de condensación lingular que no ha variado respecto a estudio previo asociado a patrón micronodular bilateral difuso. Considerar en el diagnóstico etiológico una TBC. Leve derrame pleural bilateral, de leve mayor cuantía que en examen anterior. Leve derrame pericárdico. Edema del tejido adiposo subcutáneo de la pared torácica.